TC DE TÓRAX

DESCRIPCIÓN DE HALLAZGOS:
Persiste imagen de masa que ocupa gran parte de este hemitórax izquierdo, sin variación de tamaño heterogénea, con realce de predominio periférico y sin variación. Leve derrame pleural derecho, de menor cuantia a examen previo Se observa expansion del lobulo superior izquierdo asociadoa la presencia de imágenes nodulares con distribución en árbol en brote. Se observan al menos 4 imágenes nodulares en el lobulo superior derecho de hasta 5 mm de diámetro. Grandes vasos y corazón de aspecto normal. Adenopatías en la ventana aortopulmonar y mediastino superior de hasta 1,4 cm de diámetro. Masa de partes blandas que rodea la 7° costilla derecha, asociado a alteración de la estructura cortical. Masa de partes blandas esternal inferior, con destrucción ósea de 6,4 x 5,7 cm. Masa de la pared torácica izquierda en relación a la 5° costilla en su región anterior de 8,4 x 5,9 cm, también asociado a destrucción costal, todas ellas sin variación

IMPRESIÓN DIAGNÓSTICA:
Gran masa en hemitórax izquierdo de aspecto metastásico, sin variación con examen previo Adenopatías mediastínicas. Masa de la pared torácica, compatible con implantes secundarios. Se observan al menso 4 nodulos pulmonares derechos de hasta 5 mm. Imagenes en arbol en brote en el lóbulo superior izquierdo compatibles con bronquiolitis de probable origen infeccioso.